HALLAZGOS: Aumento de tamaño de adenopatías hiliares derechas, la mayor de aproximadamente 2.4 cm. de diámetro (medía 1.3 cm.). Aumento de tamaño de adenopatías hiliares izquierdas, de 1.9 a 2.6 cm. Adenopatía paraaórtica de 1 cm. de diámetro no visible en TAC previo. Nódulo del segmento basal anterior del lóbulo inferior derecho de 6,5 mm ( medía 5 mm). Persisten las imágenes de linfangitis carcinomatosa en el lóbulo inferior derecho, apreciándose aumento del componente de vidrio esmerilado. En el segmento lingular han aparecido imágenes de septos engrosados y aumento de grosor del intersticio axial, hallazgos que no eran visibles en TAC previo. Ha aparecido derrame pleural a izquierda de leve cuantía. Persiste focos de relleno alveolar en el segmento basal posterior del lóbulo inferior izquierdo sin cambios . En partes blandas pre-esternales han aumentado de tamaño dos nódulos que actualmente miden 15 mm. aproximadamente y antes medían aproximadamente 6 mm. El compromiso mediastínico no variado significativamente salvo por la aparición de un derrame pericárdico laminar. Aumento de tamaño de adenopatías axilares izquierdas.